Informe de TC de tórax
Descripción de hallazgos: Acentuado artefacto por movimiento respiratorio, que degrada la calidad del estudio. Presencia de contenido hipodenso en tráquea y bronquios fuentes, con ocupación de la totalidad del bronquio intermediario y sus bronquios distales, asociado a atelectasia parcial de los segmentos basales de los lóbulos inferiores, mayor a derecha. Nódulos centrolobulillares, algunos con disposición de árbol en brote, con tenue halo de vidrio esmerilado, confluentes, localizados en los segmentos posterior y apical del lóbulo superior derecho. No se observa derrame pleural. Corazón de tamaño normal. Calcificaciones en arterias coronarias. Grandes vasos mediastínicos de trayecto y calibre normales. Algunas calcificaciones parietales aórticas aisladas. Linfonodos paratraqueales derechos e izquierdos superiores e inferiores, subaórticos, todas de tamaño normal. Linfonodo de 10 mm en hilio derecho. No se observa derrame pleural. No se observan lesiones óseas destructivas. Secuelas de fracturas en arcos costales anteriores izquierdos. Catéter venoso central con extremo distal en vena cava superior. Sonda de alimentación enteral discurriendo por esófago con extremo distal en cámara gástrica.
Impresión: Signos de bronquiolitis infecciosa en lóbulo superior derecho. Atelectasia parcial basal derecha asociada a obstrucción de bronquio intermediario, posiblemente por secreciones. Adenopatía hiliar derecha. Ateromatosis aortocoronaria.